Informe de TC de tórax

Hallazgos:
Árbol tráqueo-bronquial principal permeable. Grandes vasos mediastínicos de trayecto y calibre normal. Pulmones bien insuflados, sin sombras de condensación. Pequeños nodulos pulmonares bilaterales sin cambios con respecto a examen previo. Los dos nodulos de aparicion reciente descritos en el lobulo inferior derecho han desaparecido, por lo que posiblemente correspondian solo a impactación mucosa de via aerea pequeña. No se observa derrame pleural. No se observa linfonodos mediastínicos aumentados de tamaño. Corazón de tamaño normal.

Impresión diagnóstica:
Pequeños nodulos pulmonares de naturaleza indeterminada, estables en tamaño.